INFORME DE TC DE TÓRAX
HALLAZGOS: Trombo de aspecto agudo cabalgado en la bifurcación de la arteria pulmonar, extendiéndose a sus ramas derecha e izquierda. A izquierda, se extiende hacia la arteria para la língula y el lóbulo inferior, comprometiendo ramas segmentarias basal ánteromedial y basal lateral. A derecha, compromete la arteria para el lóbulo superior, medio e inferior, ramas segmentarias y subsegmentarias. Tronco de la arteria pulmonar de 27 mm de diámetro. Cámaras cardiacas de tamaño conservado, con relación VD/VI < 1. Árbol traqueo-bronquial principal permeable. En la periferia del segmento basal lateral del LII se observa un foco de relleno alveolar de base pleural sugerente de un infarto. Superficies pleurales y pericardio sin alteraciones. Corazón de tamaño normal. Grandes vasos mediastínicos de trayecto y calibre normales. No se observan linfonodos mediastínicos aumentados de tamaño. Esqueleto torácico sin lesiones traumáticas ni infiltrativas evidentes.
IMPRESIÓN DIAGNÓSTICA: Tromboembolismo pulmonar agudo que compromete el tronco de la arteria pulmonar, sus ramas derecha e izquierda y arterias lobares, segmentarias y subsegmentarias según lo descrito. No hay signos de sobrecarga ventricular. Foco de condensación en el LII, sugerente de un infarto pulmonar.